TC DE TÓRAX
HALLAZGOS: Examen técnicamente adecuado, con buena opacificación de la arteria pulmonar y sus ramas. No se observan defectos de llene en el árbol arterial pulmonar compatibles con trombos. Tronco de la arteria pulmonar de 24 mm de diámetro. Dilatación de la aurícula y ventrículo derechos, con relación VD/VI > 1. Sin derrame pericárdico. Placas de ateromatosis mixta en aorta y placas calcificadas en vasos coronarios No se observan linfonodos mediastínicos aumentados de tamaño. Leve derrame pleural bilateral. Árbol traqueo-bronquial principal permeable. Han aumentado de tamaño y densidad las extensas opacidades pulmonares, con compromiso de ambos lóbulos inferiores, segmento posterior del lóbulo superior derecho y del lóbulo medio , con areas de condensación y vidrio esmerilado con engrosamiento septal ( patrón en “crazy-paving”). Como variante anatómica se observa un "lóbulo del ácigos" Bronquiectasias y bronquiolectasias en ambos lóbulos inferiores. Resolución del neumotórax izquierdo. Esqueleto torácico sin lesiones. Cambios degenerativos de columna dorso-lumbar. Edema generalizado del tejido subcutáneo y la grasa mediastínica. Secuela de fractura esternal.
IMPRESIÓN DIAGNÓSTICA: Examen sin evidencias de tromboembolismo pulmonar. Extensa neumonía multilobar, con mayor extensión y densidad de la opacidades pulmonares al comparar con estudio previo. Leve derrame pleural. Cardiomegalia, dilatación de las cavidades derechas. Ateromatosis aortocoronaria.